INFORME DE TC DE TÓRAX
HALLAZGOS: Árbol traqueo-bronquial principal permeable. Pulmones adecuadamente insuflados, sin imágenes de condensación. Trazas de enfisema centroacinar bilateral y enfisema paraseptal leve a izquierda y sustancial a derecha. Bula de 14 mm en el lóbulo medio. Opacidad nodular focal sólida de 19 x 16 mm en el segmento apical del lóbulo superior derecho. Atelectasias subsegmentarias bilaterales de predominio en los segmentos posteriores de los lóbulos inferiores. Derrame pleural laminar bilateral. Corazón de tamaño normal. Pericardio con líquido laminar. Calcificaciones coronarias. Nódulo completamente calcificado intrapericárdico extracardíaco, de aproximadamente 15 mm adyacente a la pared anterior del VD, inespecífico. Grandes vasos mediastínicos de trayecto y calibre normales. Aorta con placas de ateroma calcificadas parietales No se observa linfonodos mediastínicos aumentados de tamaño. Catéter venoso central yugular derecho con extremo distal en la vena cava superior. Espondilosis cervico-dorsal. Fractura con acuñamiento del cuerpo vertebral T11, presenta leve pérdida de alineamiento del muro vertebral posterior. También hay disminución de altura del cuerpo vertebral T9. Secuela de fractura costal anterior izquierdo.
IMPRESIÓN: Opacidad pulmonar focal apical derecha, de naturaleza indeterminada, pudiera ser de origen inflamatorio o neoplásico. Indispensable controlar. Enfisema pulmonar. Derrame pleural laminar bilateral. Fracturas vertebrales dorsales inferiores. Ateromatosis aórtica y coronaria.